HALLAZGOS:
Arbol traqueobronquial principal permeable. Finas bandas atelectásicas en ambos lóbulos inferiores. No se observan nódulos pulmonares. Adenopatía paraesofágica superior derecha de 13 x 8. mm . Adenopatía paraesofágica inferior izquierda de 16 x 11 mm Adenopatía paraesofágica inferior derecha de 24 x 23 mm. El centro de estas adenopatías es hipodenso sugiriendo necrosis. Imagen compatible con trombosis del tronco venoso braquiocefálico, vena yugular y vena subclavia izquierda. Catéter de quimioterapia con su extremo distal en vena cava superior. Pequeño nódulo hipodenso de 6 mm en el lóbulo tiroideo derecho. Engrosamiento concéntrico del esófago distal. Se observa de menor grosor en comparación con tomografía computada previa.